TC de tórax
Hallazgos: Tráquea y bronquios permeables, de calibre conservado. Parénquima pulmonar de estructura normal, sin focos de condensación ni nódulos mayores de 3 mm. Cisura de la acigos como variante normal. No se observa derrame pleural. Grandes vasos de trayecto conservado. La aorta ascendente mide 45 mm y la descendente 31 mm. El tronco de la arteria pulmonar principal mide 26 mm. Corazón prominente en el ventrículo izquierdo. Pericardio sin alteraciones. Linfonodos hiliares y mediastínicos normales.
Impresión diagnóstica: Dilatación de aorta ascendente.